Tomografía computada de tórax

Antecedentes clínicos:
Neoplasia de recto. Control.

Descripción de hallazgos:
Pequeño nódulo en el lóbulo medio de 5 mm de 4 mm sin cambios. No han aparecido otros nódulos. Superficies pleurales normales. Aorta torácica y arteria pulmonar de calibre conservado. Corazón de tamaño normal. Vía venosa en vena cava superior. No se observan adenopatías hiliares o mediastínicas. Linfonodos cervicales inferiores axilares normales. Estructura ósea sin lesiones destructivas o infiltrativas.

Impresión diagnóstica:
Pequeño nódulo pulmonar estable.